TC de tórax

Antecedentes clínicos:
Obs neumonía covid.

Descripción de hallazgos:
Vía aérea permeable. La opacidades visibles en la radiografía corresponden a focos de aumento de atenuación en vidrio esmerilado multifocales que predominan en el lóbulo inferior derecho, sin embargo, también se observan algunos focos en el LII, LM y LSD. Atelectasia cicatricial del lóbulo superior izquierdo. Engrosamiento pleural y extensa calcificación pleural derecha. No se observa derrame pleural. Aorta de trayecto y calibre conservado. Arteria pulmonar de calibre normal. Corazón aumentado de tamaño. Linfonodos mediastínicos e hiliares de tamaño normal. Esófago de grosor conservado. Estructura ósea sin lesiones destructivas o infiltrativas.

Impresión:
Opacidades en vidrio esmerilado multifocales bilaterales, mayores en el lóbulo inferior derecho, sospechosas de neumonía covid. Signos de daño pulmonar crónico. Engrosamiento y extensa calcificación pleural derecha. Cardiomegalia.